Tomografía computada de tórax

Hallazgos:
Árbol traqueo-bronquial principal permeable. Bronquiectasias cilindricas en lobulo inferior izquierdo. Pulmones poco insuflados, atelectasia pasiva parcial del LII. Nódulo de 5 mm en segmento anterior y 10 mm en segmento posterior de LSD. Nódulo de 8 mm en segmento medial de LM. Nódulo de 3 mm en segmento apical de LID. Nódulo de 4 mm en segmento anterior de LSI. Placas pleurales no calcificadas en relación a segmento anterior de LSD. Corazón de tamaño normal. Pericardio sin alteraciones. Calcificaciones parietales aorticas y coronarias. Grandes vasos mediastínicos de trayecto y calibre normales. No se observan linfonodos mediastínicos mayores a 10 mm. Esqueleto torácico sin lesiones. Múltiples lesiones hipodensas hepáticas, algunas con calcificaciones.

Impresión diagnóstica:
Múltiples nódulos pulmonares, compatibles con implantes secundarios. Placas pleurales. Bronquiectasias. Lesiones hepáticas compatibles con implantes secundarios.